Antecedentes clínicos: Sospecha de primario oculto.
Hallazgos: Vía aérea principal permeable. No se observa focos de condensación ni nódulos pulmonares sospechosos. No se observa derrame pleural. Superficie pleural lisa. Grandes vasos mediastínicos permeables y de calibre normal. Corazón de tamaño normal, no se observa derrame pericárdico. No se identifica adenopatías mediastínicas, hiliares o axilares. Nódulos tiroideos bilaterales, los mayores a derecha de hasta 25 mm. Lesión esclerótica nodular de 16 mm en el cuerpo vertebral T2.
Impresión: Nódulos tiroideos bilaterales. Lesión esclerótica vertebral dorsal, de naturaleza indeterminada.